Tomografía computada de tórax
Hallazgos: Examen técnicamente adecuado, con buena opacificación de la arteria pulmonar y sus ramas. No se observan defectos de llene en el árbol arterial pulmonar compatibles con trombos. Tronco de la arteria pulmonar de 31 mm de diámetro. Cámaras cardiacas de tamaño conservado, con relación VD/VI < 1. Calcificaciones en los planos valvulares mitral y aórtico. Ateromatosis cálcica de la aorta y sus ramas principales, con aorta torácica de trayecto tortuoso. Placa de ateroma no calcificada en el arco aórtico, justo distal al origen de la arteria subclavia izquierda, ulcerada, con estenosis vascular aproximada de un 25%. Troncos arteriales supraaórticos permeables. No se observan linfonodos mediastínicos aumentados de tamaño. Superficies pleurales y pericardio sin alteraciones. Árbol traqueo-bronquial principal permeable. Presencia de artefacto de movimiento que limita la evaluación del parénquima pulmonar. Bronquiectasias quísticas bilaterales, en mayor medida en el LII. Opacidades pulmonares bilaterales en banda, de aspecto cicatricial. Esqueleto torácico sin alteraciones significativas.
Impresión: Examen sin evidencias de tromboembolismo pulmonar. Ateromatosis cálcica de la aorta y sus ramas principales. Placa de ateroma no calcificada en el arco aórtico, justo distal al origen de la arteria subclavia izquierda, ulcerada, con estenosis vascular aproximada de un 25%. Bronquiectasias quísticas bilaterales, en mayor medida en el LII. Opacidades pulmonares bilaterales en banda, de aspecto cicatricial.